TC DE TÓRAX
DESCRIPCIÓN DE HALLAZGOS: Tráquea, y bronquios principales permeables. Nódulo alargado adyacente a la cisura en el lóbulo superior derecho, de 4 mm (imagen 66). Nódulo de 4 mm lóbulo medio (imagen 88). Nódulo adyacente a la cisura izquierda de 3 mm (imagen 69). Los nódulos descritos no han variado con respecto a estudio previo. No se demostró nuevos nódulos pulmonares. Superficies pleurales normales, sin derrame pleural. Pericardio fino, y sin derrame. Ganglio epipericárdico derecho de 5 mm. Nódulo adyacente a cisura mayor izquierda de 3 mm (imagen 69). Aorta torácica de calibre normal, calcificación leve del arco aórtico. Arteria pulmonar de calibre conservado. No se demostró adenopatías mediastínicas. Corazón de tamaño normal.
IMPRESIÓN: Nódulos pulmonares de aspecto indeterminado, estables. Ganglio epipericárdico levemente aumentado de tamaño, sin cambios. Ateromatosis aórtica.